Hallazgos: Árbol traqueo bronquial principal permeable. No se observan imágenes de condensación. Algunas imágenes quísticas pulmonares en lóbulos superiores, peribroncovasculares, inespecíficas. Múltiples imágenes nodulares sólidas en todos los lóbulos pulmonares de distribución al azar, de distinto tamaño, algunas con centro hipodenso y otras cavitadas, las mayores en el lóbulo inferior izquierdo subpleurales de hasta 33 mm. Leve engrosamiento septal bilateral y tenue vidrio esmerilado, mayor en lóbulos superiores, inespecíficos. Superficies pleurales y pericardio sin alteraciones. Corazón de tamaño normal. Grandes vasos mediastínicos de trayecto y calibre normales. Existen placas calcificadas parietales en aorta, troncos supraaórticos y arterias coronarias. Pequeño trombo periférico en la bifurcación de la arteria pulmonar interlobar derecha, de aspecto antiguo. Linfonodo redondeado en el espacio prevascular, de 8 mm. No se observa linfonodos mediastínicos mayores de 10 mm. Esqueleto torácico sin lesiones óseas de carácter agresivo. Reservorio subcutáneo pectoral izquierdo con catéter con extremo en vena innominada. Pequeño nódulo de 7 mm subcutáneo profundo en región pectoral izquierda.
Impresión diagnóstica: Nódulos pulmonares bilaterales compatibles con implantes secundarios. Signos de tromboembolismo pulmonar crónico derecho. Ateromatosis de aorta torácica, coronaria y de troncos supraaórticos.